Tomografía computada de tórax

Descripción de hallazgos:
Árbol tráqueo-bronquial principal permeable. Grandes vasos mediastínicos de trayecto y calibre normal. Tronco de arteria pulmonar mide 29 mm. Condensación del segmento apical y segmentos posterior del lóbulo superior derecho, con broncograma aéreo, en el segmento apical se observa imagen sugerente de cavitación que mide 34 x 20 mm. No se observa derrame pleural. Linfonodos paratraqueales derechos aumentados de tamaño, hasta 1 mm. Corazón de tamaño normal.

Impresión diagnóstica:
Imagen compatible con neumonía cavitada del lóbulo superior derecho, asociada a adenopatías mediastínicas.